TOMOGRAFÍA COMPUTADA DE TÓRAX

HALLAZGOS:
Árbol traqueo-bronquial principal permeable. Engrosamiento bronquial. Focos de condensación en los segmentos basales del lóbulo inferior derecho, lóbulo medio, língula y segmentos basales del lóbulo inferior izquierdo, asociado a disminución de volumen de éste. Nódulo de 4 mm en el ápice derecho. Derrame pleural bilateral de leve cuantía. Pericardio sin alteraciones. Corazón aumentado de tamaño. Grandes vasos mediastínicos de trayecto y calibre normales. Ateromatosis del arco aórtico. Múltiples linfonodos mediastínicos aumentados de tamaño.

IMPRESIÓN:
Múltiples focos de condensación bilaterales y atelectasia de los segmentos basales del lóbulo inferior izquierdo. Derrame pleural bilateral. Cardiomegalia. Adenopatías mediastínicas. Pequeño nódulo pulmonar derecho. Ateromatosis aórtica.